TC DE TÓRAX

DESCRIPCIÓN DE HALLAZGOS:
Árbol traqueo-bronquial principal permeable. Nódulo sólido de 4 mm en el segmento superior del LII. Fina opacidad pulmonar lineal basal izquierda de aspecto residual. No se observan linfonodos mediastínicos aumentados de tamaño. Corazón de tamaño normal. Pericardio sin alteraciones. Grandes vasos mediastínicos de calibre y trayecto conservados, permeables. No se observa derrame pleural.

IMPRESIÓN:
Nódulo pulmonar en lóbulo inferior izquierdo de aspecto indeterminado.